Tomografía computada de tórax

Hallazgos:
Traqueostomía. Árbol traqueo bronquial principal permeable. Engrosamiento de las paredes bronquiales. Moderado enfisema centrolobulillar y paraseptal bilateral, con bulas de hasta 20 mm a izquierda, sin cambios. Resolución de las opacidades de relleno alveolar y vidrio esmerilado bilaterales, persistiendo sólo una opacidad focal de aproximadamente 17 mm en el segmento posterior del lóbulo superior derecho (imagen 94), que previamente medía 22 mm y era de mayor densidad. Nódulos pulmonares calcificados bilaterales, el de mayor tamaño en el segmento apical del lóbulo superior derecho, mide 11 mm, benignos. No se observa nódulos sospechosos. Superficies pleurales sin alteraciones, sin derrame. Pericardio fino. Corazón de tamaño normal. Grandes vasos mediastínicos de trayecto y calibre conservados. Ateromatosis aorto-coronarias calcificada y de los vasos supraaórticos. La aorta descendente presenta placas de superficie ulcerada. No se observa linfonodos mediastínicos aumentados de tamaño. Linfonodos calcificados subcarinales e hiliares derechos. Esqueleto torácico sin lesiones traumáticas ni infiltrativas. Pequeña hernia hiatal por deslizamiento.

Impresión diagnóstica:
Resolución casi completa de los focos de relleno alveolar y vidrio esmerilado bilaterales. Moderado enfisema pulmonar, sin cambios. Ateromatosis aortocoronaria y de los vasos supraaorticos. Pequeña hernia hiatal.